Informe de TC de tórax
Descripción de hallazgos: Examen técnicamente adecuado, con buena opacificación de la arteria pulmonar y sus ramas. No se observan defectos de llene en el árbol arterial pulmonar compatibles con trombos. Tronco de la arteria pulmonar de 27 mm de diámetro. Cámaras cardiacas de tamaño conservado, con relación VD/VI < 1. Grandes vasos mediastínicos de trayecto y calibre normal. Ateromatosis aórtica y de vasos supraaórticos. Linfonodos aumentados en número y tamaño, miden hasta 18 mm de diámetro mayor, de ubicación prevascular, paraaórtica, subaórtica, paratraqueales, subcarinales e hiliares bilaterales. Superficies pleurales y pericardio sin alteraciones. Árbol traqueo-bronquial principal permeable. Pulmones hipoinsuflados, sin imágenes de condensación. Leve enfisema paraseptal de lóbulos superiores. Bandas atelectásicas basales derechas. Esqueleto torácico sin lesiones traumáticas ni infiltrativas evidentes.
Impresión: Examen sin evidencias de tromboembolismo pulmonar ni neumonía. Múltiples adenopatías mediastínicas e hiliares, pudiesen estar en contexto de un trastorno linfoproliferativo. Leve enfisema pulmonar. Ateromatosis aórtica y de vasos supraaórticos.